Descripción de hallazgos: Árbol traqueo-bronquial principal permeable. Algunos pequeños nódulos en vidrio esmerilado en lóbulos superiores, no mayores de 6 mm. No se observan otros nódulos. Trazas de enfisema centrolobulillar. No se observa derrame pleural. Corazón de tamaño normal. Superficie pericárdica sin alteraciones. Grandes vasos mediastínicos de calibre conservado. Múltiples placas de ateroma aorticas, algunas de ellas calcificadas y otras no calcificadas de superficie ulcerada en arco y en porción descendente proximal. No se observan adenopatías mediastínicas. Cambios degenerativos dorsales. No se observan lesiones óseas destructivas. Pequeña deformidad de la cortical externa del cuerpo proximal del esternón, inespecífica, puede ser secuelar. Nódulo tiroideo derecho de 6 mm.
Impresión: Pequeños nódulos en vidrio esmerilado en lóbulos superiores, de naturaleza indeterminada, pueden ser origen inflamatorio, se sugiere controlar en 3 a 6 meses. Ateromatosis aórtica. Nódulo tiroideo derecho.